TOMOGRAFÍA COMPUTADA DE TÓRAX
DESCRIPCIÓN DE HALLAZGOS: Tubo traqueal bien situado. Tráquea y bronquios permeables, de calibre normal. Opacidades de relleno alveolar y en vidrio esmerilado de distribución parchada en ambos pulmones, tanto centrales como periféricas, estos últimos destacados especialmente en las regiones media e inferiores de ambos pulmones. Condensación en ambos lóbulos inferiores que predominan en las regiones basales posteriores. Grandes vasos de trayecto normal. Aumento de calibre del tronco de la arteria pulmonar (33 mm.). Corazón de tamaño normal. Pericardio sin alteraciones. Linfonodos hiliares y mediastínicos de tamaño normal.
IMPRESIÓN DIAGNÓSTICA: Extensas opacidades de relleno alveolar y en vidrio esmerilado bilateral no específicas. Su distribución plantea el diagnóstico diferencial entre neumonia organizada, compromiso mixto de infección y neumonia organizada concomitante, y un distress respiratorio.